TC de tórax
Descripción de hallazgos: El nódulo del segmento apical del lóbulo superior derecho persiste y mide 3 mm. Hay una opacidad nodular ovalada en el plano cisural menor derecho, de 5 mm, que no ha variado respecto de estudio previo. Mínimo engrosamiento del tejido linfoide del hilio pulmonar derecho, sin conformar una adenopatía propiamente tal, con un espesor que no supera los 7 mm, y de menor tamaño que en estudio previo. No observo adenopatías mediastínicas, hiliares ni supraclaviculares. Aorta torácica elongada tortuosa y con escasa calcificación parietal del arco y segmento descendente. Calcificaciones en arterias coronarias. Corazón de tamaño normal. No hay derrame pleural ni pericardico En cortes que incluyen abdomen superior destaca una lesión aplanada ubicada en el espacio periesplénico subdiafragmático izquierdo que presenta un patrón de impregnación similar al bazo y ha permanecido estable desde estudio previo, probablemente tejido esplénico accesorio. Disminución de la densidad del hígado, difusa.
Impresión: Disminución de tamaño de linfonodos del hilio pulmonar derecho, en el presente control no se observa adenopatías hiliares ni mediastínicas. Nódulos pulmonares derechos estables. Esteatosis hepática difusa.